TC de tórax
Hallazgos: Árbol tráqueo-bronquial principal permeable. No observo focos de condensación. Tres nódulos paracisurales derechos de hasta 6 mm, sin cambios. En la língula hay dos nódulos sólidos menores a 5 mm, sin cambios respecto a estudio previo. No han aparecido nuevos nódulos. No observo derrame pleural. Corazón de tamaño normal. No observo derrame pericárdico. Tronco de arteria pulmonar aumentado de calibre hasta 32 mm. Resto de los vasos mediastínicos de calibre normales. No se observan linfonodos mediastínicos ni hiliares aumentados de tamaño. Esqueleto torácico sin lesiones destructivas. Gran lesión renal quística derecha exofítica de hasta 57 mm sin cambios respecto a estudio previo.
Impresión: Nódulos pulmonares bilaterales sin cambios respecto a estudio previo, de naturaleza indeterminada. Aumento del diámetro del tronco de la arteria pulmonar.